Informe de TC de tórax
Antecedentes clínicos cáncer intraoral del trígono retromolar. Se dispone de PET CT del 04/09/2018. Hallazgos. Tráquea y bronquios de calibre normal, permeables. Nódulo pulmonar sólido de bordes espiculados en el segmento anterior de lóbulo superior izquierdo de 17 mm (imagen 64), en estudio previo medía 7 mm. Nódulo central adyacente al bronquio segmentario posterior del lóbulo superior derecho de 5 mm (imagen 110 ) no evidente en estudio previo. Opacidades aplanadas, de aspecto residual en vértice pulmonar izquierdo, sin variación. No se observa derrame pleural. Corazón con leve mayor tamaño de las cámaras derechas. Adelgazamiento de la pared apical del VI. Arteria pulmonar de calibre normal. Aorta de calibre normal, con algunas placas de ateroma no calcificadas en las paredes. Leve dilatación de arterias bronquiales desde la aorta descendente, hasta 2,2 mm. No se identifica adenopatías en mediastino ni hiliares. No se identifica lesiones óseas destructivas.
Impresión: Nódulo del lóbulo superior izquierdo de mayor tamaño, nódulo nuevo del lóbulo superior derecho, sugerentes de implantes.